Informe de TC de tórax

Hallazgos:
El catéter venoso derecho tiene su extremo en la vena mamaria interna derecha. Ha aparecido una condensación en el lóbulo superior derecho a esta misma a nivel, periférico. Moderado ascenso del hemidiafragma derecho con atelectasia pasiva parcial del lóbulo medio y de los segmentos basales del lóbulo inferior derecho. Atelectasia subsegmentaria basal izquierda. Los nódulos pulmonares descritos previamente permanecen no han variado su tamaño. No se observa engrosamiento ni derrame pleural. Corazón y grandes vasos sin cambios. La vena braquiocefálica izquierda está disminuida de calibre, impresiona como un trombo en su región distal. No observo linfonodos hiliares o mediastínicos aumentados de tamaño. Estructura ósea sin lesiones.

Impresión:
Catéter de quimioterapia en vena mamaria interna derecha. Condensación pulmonar adyacente en el lóbulo superior derecho. Signos de paresia frénica derecha, Nódulos pulmonares sin cambios.